Hallazgos: Árbol traqueobronquial principal permeable. Múltiples focos de vidrio esmerilado bilaterales, parcheados, con distribución periférica y algunos con morfología redondedada, en todos los lóbulos pulmonares. Atelectasias subsegmentarias en los lóbulos inferiores. No se observan nódulos pulmonares de aspecto sospechoso. Superficies pleurales y pericardio sin alteraciones. Corazón de tamaño normal. Grandes vasos mediastínicos de trayecto de calibre normal. No se identifican linfonodos mediastínicos mayores de 10 mm. No se observan lesiones óseas de aspecto todo agresivo. Segmento visible del abdomen se identifican lesión de aspecto quística hepática debe 18 mm en el segmento VII.
Impresión diagnóstica: Múltiples focos de vidrio esmerilado bilaterales, con patrón clínico para COVID. Lesión de aspecto quística hepática.